Descripción de hallazgos: Tráquea y bronquios principales pemreables y de calibre normal. No se observan nódulos pulmonares ni signos de linfangitis. Superficies pleurales normales. Grandes vasos de configuración y calibre conservado. No se observa linfonodos hiliares o mediastínicos aumentados de tamaño. Corazón de tamaño normal. Lesiones líticas en columna cervical, columna lumbar, octava costilla derecha y espina de la escápula derecha compatible con metástasis.
Impresión: Examen sin hallazgos sugerentes de diseminación secundaria intratorácica. Metástasis óseas.